Hallazgos: Árbol traqueo-bronquial principal permeable. Pulmones adecuadamente insuflados, sin imágenes de condensación ni nódulos de aspecto sospechoso. Banda atelectásica de aspecto cicatricial en el segmento superior del lóbulo inferior izquierdo, sin cambios. Moderado enfisema centrolobulillar y paraseptal. Pequeñas bulas en el apicales de hasta 13mm. No observo derrame ni engrosamiento pleural. Corazón de tamaño normal. Grandes vasos mediastínicos de trayecto y calibre normales. Placas ateromatosas cálcicas marginales de pared aórtica. No se observan linfonodos mediastínicos aumentados de tamaño.
Impresión: Sin evidencias de recidiva tumoral. Moderado enfisema pulmonar. Cicatriz en el lóbulo inferior izquierdo. Ateromatosis aórtica.